Antecedentes: Cáncer de mama derecha operado, control. No se cuenta con exámenes previos. Hemos. Vía aérea principal permeable. Pequeños focos de relleno alveolar peribroncovasculares y periféricos retráctiles en el lóbulo superior derecho y lóbulo medio. No se observa nódulos pulmonares ni derrame pleural. Grandes vasos mediastínicos permeables y de calibre conservado. Corazón de tamaño conservado. No se observa derrame pericárdico. Reservorio de quimioterapia en región pectoral izquierda, con extremo distal de catéter en vena cava superior. Esqueleto torácico sin lesiones destructivas. Foco esclerótico en el cuerpo vertebral T1, inespecífico, pudiera corresponder a foco de enostosis. Pequeños nódulos hipodensos tiroideos bilaterales. Cambios quirúrgicos en mama derecha y región axilar derecha. No se observa adenopatías mediastínicas, hiliares ni en las cadenas mamarias. Pequeño nódulo vascularizado de 4 mm en la región axilar derecha, inespecífico.

Impresión diagnóstica:
Sin evidencias de diseminación secundaria. Cambios de aspecto actínico en el pulmón derecho. Nódulos tiroideos.